Informe de TC de tórax
Descripción de hallazgos: Vía aérea principal permeable. Tenues focos de vidrio esmerilado de distribución periférica en el segmento superior y basal lateral del LID y en los segmentos superior, basal posterior y lateral del LII , que se asocian a finas bandas lineales subpleurales. No se observan focos de condensación. Finas atelectasias subsegmentarias bibasales. No se identifica derrame pleural. Grandes vasos mediastínicos de trayecto y calibre habitual. Leve ateromatosis calcificada aórtica. Corazón de tamaño normal, no se observa derrame pericárdico. Calcificaciones coronarias. Linfonodos mediastínicos de tamaño normal. Pequeña hernia hiatal. No se observa lesiones óseas de aspecto agresivo. Imagen redondeada de paredes parcialmente calcificadas en adyacente al hilio renal derecho, podría corresponder a un aneurisma.
Impresión: Opacidades en vidrio esmerilado bilaterales, estos hallazgos son altamente sugerentes de neumonía por COVID 19. Ateromatosis aortocoronaria. Imagen sugerente de aneurisma de arteria renal derecho.